Tomografía computada de tórax

Descripción de hallazgos:
Examen técnicamente adecuado, con buena opacificación de la arteria pulmonar y sus ramas. No se observan defectos de llene en el árbol arterial pulmonar compatibles con trombos. Tronco de la arteria pulmonar de 26 mm de diámetro. Cámaras cardiacas de tamaño conservado, con relación VD/VI < 1. Grandes vasos mediastínicos sin alteraciones. Catéter venoso subclavio derecho, con extremo en vena cava superior. No se observan linfonodos mediastínicos aumentados de tamaño. Sonda enteral con extremo en fondo gástrico. Superficies pleurales y pericardio sin alteraciones. Traquea y ambos bronquios principales permeables, ocupación completa de bronquio lobar inferior izquierdo por contenido hipodenso, con condensación postobstructiva y broncograma mucoso lobar a distal. Contenido espumoso compatible con secreciones en bronquio principal izquierdo. Opacidades multisegmentarias en arbol en brote bilaterales compatible con bronquiolitis. Impactaciones mucosas en bronquios subsegmentarios lingulares. Mínimo enfisema paraseptal. Esqueleto torácico sin lesiones. Edema generalizado.

Impresión diagnóstica:
Examen sin evidencias de tromboembolismo pulmonar. Oclusión del bronquio lobar con material sugerente de tapón mucoso asociado a a consolidación posobstructiva del LII, ocupación parcial del bronquio derecho por secresiones. Opacidades nodulares irregulares bilaterales de probable origen inflamatorio-infeccioso.